INFORME DE TC DE TÓRAX

HALLAZGOS:
Se compara con tomografia computada previa del 11.03.10. Tráquea y bronquios principales permeables. Nódulo de 3 mm en el segmento lateral del lobulo medio. Nódulo de 3 mm en el segmento basal anterior del lobulo inferior derecho. Nódulo de 3 mm en el segmento lingular inferior. No presentan variaciones de tamaño con respecto a tomografia previa. Finas bandas atelectásicas bibasales. Grandes vasos de configuración y calibre normal. Aorta con calcificaciones parietales. No se observan linfonodos hiliares ni mediastínicos aumentados de tamaño. Corazón de tamaño normal. Hernia hiatal Cateter de quimioterapia con su extremo distal en vena cava superior.

IMPRESIÓN DIAGNÓSTICA:
Pequeños nódulos pulmonares de carácter indeterminado, sin cambios con respecto a examen previo